Informe de TC de tórax
Descripción de hallazgos: Estudio técnicamente limitado por artefacto de movimiento respiratorio. Examen técnicamente adecuado, con buena opacificación de la arteria pulmonar y sus ramas. No se observan defectos de llene en el árbol arterial pulmonar compatibles con trombos. Tronco de la arteria pulmonar de 22 mm de diámetro. Cámaras cardiacas de tamaño conservado, con relación VD/VI < 1. Pequeñas placas cálcicas parietales en el cayado aórtico, aorta descendente y coronaria. Vasos supraaórticos elongados y con placas de ateroma calcificadas en sus segmentos proximales, no determinan estenosis significativa. No se observan linfonodos mediastínicos aumentados de tamaño. No se observa derrame pericárdico. Derrame pleural bilateral de leve cuantía. Árbol traqueo-bronquial principal permeable. Condensaciones atelectásicas ni laterales en los segmentos basales posteriores. Bandas atelectásicas subsegmentarias basales bilaterales. Nódulo subsólido subpleural en el segmento anterior del lóbulo superior izquierdo. Cambios degenerativos que segmentarios en columna dorsal. Presencia de gas en la vía biliar intrahepática. Imagen ovalada hiperdensa impresiona estar dentro del esófago distal, que mide 12 mm. Leve cantidad de líquido peritoneal peri hepático y peri esplénico.
Impresión: Examen negativo para TEP. Nódulo subsólido pulmonar izquierdo, de aspecto específico, no visualizado estudio previo. Condensaciones atelectásicas bibasales. Derrame pleural bilateral de leve cuantía. Ateromatosis cálcica aortocoronaria y proximal de vasos supraaórticos. Aerobilia. Imagen hiperdensa dentro del esófago distal podría corresponder a fármaco/comprimido. Ascitis leve cuantía en los segmentos abdominales visualizados.